Tomografía computada de tórax
Hallazgos: Examen con artefacto por movimiento respiratorio y cardíaco, buena opacificación de la arteria pulmonar y sus ramas. No se observan defectos de llene en el árbol arterial pulmonar compatibles con trombos. Tronco de la arteria pulmonar de 25 mm de diámetro. Cámaras cardiacas de tamaño conservado, con relación VD/VI < 1. No se observa derrame pericárdico. Aorta permeable y de calibre normal. No se observan linfonodos mediastínicos aumentados de tamaño. Ha aparecido derrame pleural leve bilateral, mayor a derecha. Árbol traqueo-bronquial principal permeable. Se ha introducido un tubo endotraqueal con extremo distal a 23 mm de la carina. Ascenso de la cúpula frénica derecha. Aumento significativo del compromiso pulmonar multifocal, con presencia de extensas condensaciones de predominio peribroncovascular, especialmente en las regiones anteriores de los lóbulos superiores, en casi la totalidad del lóbulo medio y también otras condensaciones parcheadas peribroncovasculares en los lóbulos inferiores, estas últimas asociada a leve dilatación bronquial. Leve vidrio esmerilado rodeando los focos de condensación. Esqueleto torácico sin lesiones traumáticas ni infiltrativas evidentes. Sonda enteral con un loop en el lumen gástrico extremo distal en la primera porción del duodeno. Catéter central periférico derecho con extremo distal insinuado en vena braquiocefálica derecha.
Impresión: Examen sin evidencias de tromboembolismo pulmonar. Aumento significativo del compromiso pulmonar multifocal, con predominio de condensación, por sus características considerar componente de neumonía en organización. Leve derrame pleural bilateral.